HALLAZGOS: Árbol tráqueo-bronquial principal permeable. Grandes vasos mediastínicos de trayecto y calibre normales. Pulmones bien insuflados. Nódulo denso de 5 mm en segmento lingular superior. No se observa derrame pleural. No se observa linfonodos mediastínicos aumentados de tamaño. Lesión esternal mixta (lítica y esclerótica) no expansiva con destrucción de ambas corticales . Lesión de similares características en el arco anterior de la segunda costilla derecha, sin compromiso de las corticales. Imagen focal hipodensa en el cuerpo de la cuarta vértebra dorsal. Imagen focal esclerótica de 6 mm en el pediculo derecho de la 12 vértebra dorsal y otra mixta en el borde anterior de esta vértebra. Resección parcial del arco posterior de la séptima costilla derecha, con callo óseo en formación y clips metálicos en partes blandas adyacentes. Corazón de tamaño normal.
IMPRESIÓN: Nódulo pulmonar lingular de naturaleza indeterminada. Lesión óseas compatibles con localizaciones secundarias.